Informe de TC de tórax

Hallazgos:
Artefacto por movimiento respiratorio, que disminuye la calidad de imagen. Tráquea y bronquios principales permeables. Engrosamiento parietal bronquial y bronquiectasias cilíndricas aisladas en el lóbulo superior izquierdo. Vasos mediastínicos de trayecto y calibre normal. Tronco de arteria pulmonar mide 28 mm. Calcificaciones parietales en aorta y arterias coronarias. No se observa condensación. Nódulo calcificado en segmento anterior de LSD y algunos de menos de 2 mm bilaterales, benignos. No se observa nódulos pulmonares sospechosos. Micronódulos en la periferia del lóbulo inferior izquierdo, inespecíficos. Leve enfisema pulmonar paraseptal. No se observan signos de enfermedad pulmonar intersticial. No se observa derrame pleural. No se observa linfonodos mediastínicos aumentados de tamaño. Linfonodo calcificado subcarinal. Cardiomegalia, principalmente por crecimiento de las aurículas. No se observa derrame pericárdico. Esqueleto torácico sin lesiones traumáticas ni destructivas. Quiste parapiélico renal izquierdo.

Impresión:
Leve enfisema pulmonar. Cardiomegalia. Ateromatosis aortocoronaria.